TC de tórax
Antecedentes clínicos: Observación tromboembolismo pulmonar. Antecedentes de cáncer de colon operado. Se dispone de tomografía computada del 19 de marzo del 2019.
Hallazgos: No se observa defectos endoluminales sugerentes de tromboembolismo. Arteria pulmonar de calibre normal, mide 22 mm. Ascenso diafragmático mayor a derecha. Se ha agregado leve derrame pleural bilateral, mayor a izquierda. Atelectasias bibasales. No se han agregado áreas de condensación ni lesiones nodulares pulmonares. Corazón de tamaño normal. Calcificaciones coronarias No hay evidencias de derrame pericárdico. La vena yugular derecha presenta dilatación e imagen endoluminal hipodensa, que puede corresponder a trombo o a artefacto por flujo. No se identifica adenopatías. No se han agregado lesiones óseas.
Impresión: Examen sin evidencias de tromboembolismo pulmonar. Leve derrame pleural bilateral, mayor a izquierda.